INFORME DE TC DE TÓRAX

HALLAZGOS:
Árbol traqueo-bronquial principal permeable. No se observan focos de condensación. Nódulos de 4 y 6 mm en el LSD (imagen 39, 61, 74). Nódulo de 4 mm en el LID (imagen 110). Nódulo de 4 mm en el LII (imagen 108). Además se observan otros nódulos de 3 mm o menos en ambos pulmones. Superficies pleurales y pericardio sin alteraciones. Corazón de tamaño normal. Grandes vasos mediastínicos de trayecto y calibre normales. No se observan linfonodos mediastínicos aumentados de tamaño. Esqueleto torácico sin lesiones traumáticas ni infiltrativas evidentes.

IMPRESIÓN DIAGNÓSTICA:
Nódulos pulmonares, algunos de aspecto sospechoso, dado sus antecedentes clínicos.